TOMOGRAFÍA COMPUTADA DE TÓRAX
HALLAZGOS: Vía aérea principal permeable. Parénquima pulmonar sin alteraciones. Corazón de tamaño normal. Pericardio sin alteraciones. Superficies pleurales normales. Grandes vasos mediastínicos de calibre y trayecto conservados. La aorta ascendente mide 29 mm y la descendente 23 mm. El tronco de la arteria pulmonar mide 24 mm. No se observan linfonodos mediastínicos aumentados de tamaño. Linfonodos axilares bilaterales aumentados de tamaño, de hasta 23 mm a izquierda. Esqueleto torácico sin alteraciones.
IMPRESIÓN DIAGNÓSTICA: Adenopatías axilares bilaterales.